HALLAZGOS: Artefacto de movimiento lo que limita la interpretación de la imagen. Árbol traqueo-bronquial principal permeable. Pulmones adecuadamente insuflados, sin imágenes de condensación ni nódulos pulmonares sospechosos mayores de 6 mm. Superficies pleurales y pericardio sin alteraciones, en especial no se identifica neumotórax ni neumomediastino. Corazón de tamaño normal. Grandes vasos mediastínicos de trayecto y calibre normales. No se observan linfonodos mediastínicos aumentados de tamaño. Esqueleto torácico sin lesiones infiltrativas evidentes. Hígado de contornos nodulares, bordes romos y cisuras amplias, con prominencia del lóbulo caudado, asociado a circulación colateral perigástrica y periesplénica. Pequeña hernia hiatal. Estómago poco distendido, con material de hemostasia en el cuerpo y fondo.
IMPRESIÓN DIAGNÓSTICA: Tomografía computada de tórax sin hallazgos patológicos. Daño hepático crónico con signos de hipertensión portal. Pequeña hernia hiatal